Descripción de hallazgos:
Árbol tráqueo-bronquial principal permeable. Pulmones bien insuflados, sin imágenes de condensación. Nódulo sólido de 3 mm cisural a nivel de segmento superior del lóbulo inferior. No se observa derrame pleural. No se observa linfonodos mediastínicos aumentados de tamaño. Linfonodo hiliar izquierdo calcificado. Grandes vasos mediastínicos de trayecto y calibre normal. Posible defecto de llene de la rama arterial pulmonar para el segmento basal anteromedial del lóbulo inferior izquierdo. Corazón de tamaño normal. No se observan signos de sobrecarga ventricular derecha. Imagen focal esclerótica de 11 mm en sexto arco costal izquierdo. Catéter venoso central derecho con extremo en vena cava superior. Imagen nodular de 4 mm en el lóbulo tiroideo derecho.

Impresión diagnóstica:
Lesión esclerótica de la sexta costilla izquierda de naturaleza indeterminada. Posible tromboembolismo pulmonar izquierdo.